Informe de TC de tórax
Hallazgos: Árbol traqueobronquial principal permeable. No se observan focos de condensación. Nódulo en vidrio esmerilado en el segmento posterior del lóbulo superior derecho de 4 mm (imagen 159). Pequeños nódulos pulmonares 5 mm (imagen 162) pericisural derecho, subpleurales en el lóbulo medio (imagen 222), basal lateral del lóbulo inferior izquierdo (imagen 288), segmento anterior del lobulo superior izquierdo, con características de linfonodo intrapulmonar. Pequeños nódulos calcificados bilaterales, benignos. Tenue retículo en el lóbulo medio, inespecífico. Leve enfisema paraseptal. Superficies pleurales y pericardio sin alteraciones. Corazón de tamaño normal. Finas calcificaciones en plano valvular aórtico. Grandes vasos mediastínicos de trayecto y calibre normal. Tronco común para la arteria braquiocefálica derecha y carótida común izquierda como variante. Leve ateromatosis aórtica. No se identifican linfonodos mediastínicos aumentados de tamaño. Nódulo hipodenso tiroideo derecho de 6 mm. Lesión hipodensa parcialmente visible en el polo superior renal izquierdo, concordante con quiste. Lesiones escleróticas en cuerpo vertebral T3 y elementos posteriores de T4.
Impresión: Pequeño nódulo en vidrio esmerilado en lóbulo superior derecho. Leve enfisema pulmonar. Leve ateromatosis aórtica. Pequeño nódulo tiroideo derecho. Lesiones escleróticas en cuerpos vertebrales dorsales, indeterminadas.